Informe de TC de tórax

Hallazgos:
Persiste la lesión nodular bilobulada en la periferia del segmento del segmento apicoposterior del lobulo superior izquierdo, sin cambios. Las imágenes de enfisema paraseptal asociadas a elementos de fibrosis cortical en ambos pulmones tampoco presenta variaciones. Ha desaparecido el foco de condensación del lóbulo inferior izquierdo. Las adenopatías mediastínicas han disminuido de tamaño. Aorta de de trayecto y calibre normal, con placas ateromatosas en sus paredes. No se observa derrame pleural. Persiste el aumento de grosor de la glándula SSRR izquierda